TC de tórax
Hallazgos: Árbol tráqueo-bronquial principal permeable. Grandes vasos mediastínicos de trayecto y calibre normal. El tronco de la arteria pulmonar mide 27 mm de diámetro, la aorta ascendente 32 mm y la descendente 23 mm. Pulmones bien insuflados, sin imágenes de condensación ni nódulos mayores de 2 mm. Se observa leve enfisema paraseptal en lóbulos superiores, estable. Se observan dos pequeñas hernias diafragmáticas posteriores de contenido adiposo, sin significado patológico. No se observa derrame pleural ni pericardico. No se observa linfonodos mediastínicos aumentados de tamaño. Corazón de tamaño normal. Escasas placas ateromatosas calcificadas en el arco aortico. Esqueleto óseo torácico sin alteraciones
Impresión: Leve enfisema pulmonar. Ateromatosis aortica.